INFORME DE TC DE TÓRAX

DESCRIPCIÓN DE HALLAZGOS:
Secreciones que obstruyen parcialmente en bronquio principal izquierdo y completamente el bronquio lobar inferior izquierdo. Tubo traqueal con extremo distal a 8 mm sobre la carina. Focos de relleno alveolar mal delimitados en las regiones posteriores de lóbulo inferior derecho y lóbulos superiores. Atelectasia y condensación del lóbulo inferior izquierdo. No identifico derrame pleural. Prótesis valvular aórtica y signos de reemplazo aorta ascendente, arco y primera porción de aorta descendente. Flap de disección de aorta torácica descendente caudal a vena pulmonar inferior izquierda hacia distal, que compromete el tronco celiaco. Moderada cantidad de líquido rodeando la aorta en el mediastino, levemente hiperdenso, de aspecto hemático, en contexto postquirúrgico. No se observa neumomediastino ni colecciones delimitadas. Dilatación de tronco de arteria pulmonar mide 33 mm. Troncos supraaórticos permeables en el origen. Corazón de tamaño normal, leve cantidad de líquido pericárdico. Calcificaciones en arterias coronarias. No observo linfonodos aumentados de tamaño. No se observa lesiones óseas de aspecto agresivo. Catéter venoso central yugular derecho con extremo distal en vena cava superior. Se observan 3 tubo de drenaje que ingresan por región subxifoidea, 1 con extremo distal en cavidad pleural derecha y los otros dos izquierdos. Electrodos epicárdicos. Suturas metálicas de estereotomía continuas, bien alineadas. Leve cantidad líquido libre peritoneal perihepático y gotiera parietocólica izquierda. Signos de edema periportal. Nódulo sólido suprarrenal izquierdo de 20 mm.

IMPRESIÓN DIAGNÓSTICA:
Relleno alveolar y atelectasia de los lóbulos inferiores, con obstrucción bronquial lobar inferior izquierda completa, sugerentes de neumonía aspirativa. Cambios post quirúrgicos mediastínicos. Tubo traqueal en posición baja. Disección de aorta descendente. Dilatación de la arteria pulmonar. Ateromatosis aórtica.